TC de tórax

Hallazgos:
Examen parcialmente limitado por artefacto de movimiento e hipoinsuflación. Tubo traqueal bien posicionado. Tráquea y bronquios principales permeables. Pulmones poco insuflados, no identificando focos de condensación categóricos. Pequeños opacidades nodulares bilaterales, algo mayores en ambos lóbulos superiores y lóbulo inferior derecho. Leve a moderado derrame pleural bilateral, de densidad líquida y sin signos de loculación, asociado a atelectasia parcial de ambos lóbulos inferiores y subsegmentarias en lóbulo superior derecho. Tenues opacidades en vidrio esmerilado difuso, algo mayor en relación a los segmentos que permanecen expandidos del lóbulo superior derecho y de ambos lóbulos inferiores. No se observa derrame pericárdico. Grandes vasos mediastínicos de calibre y trayecto conservado. Corazón de tamaño normal. No se identifican linfonodos mediastínicos mayores de 10 mm. Pequeñas adenopatías axilares bilaterales de hasta 13 mm y cervicales bajas bilaterales en los segmentos visibles. Esqueleto torácico sin lesiones de aspecto agresivo evidentes. Sonda cursando por esófago, con extremo distal avanzado al abdomen. Líneas venosas epicutánea y yugular derechas, con extremo distal en vena cava superior.

Impresión:
Pequeñas opacidades nodulares bilaterales, que pudieran ser de origen inflamatorio infeccioso. Leve a moderado derrame pleural bilateral, con atelectasia parcial de ambos lóbulos inferiores. Pequeñas adenopatías axilares y cervicales bilaterales.